Hallazgos:
Tubo endotraqueal con su extremo distal en bronquio intermedio. Extensos focos de condensación en lóbulo inferior izquierdo y lóbulo superior derecho. Focos de menor tamaño en lóbulo medio y lóbulo inferior derecho. No se observa neumotórax ni derrame pleural. Camaras cardiacas aumentadas de tamaño en forma global. Calcificaciones parietales aorticas y en arterias coronarias.